TC de tórax

Hallazgos:
Examen limitado por artefacto de movimiento cardiaco. Aorta permeable, presenta calibre y trayecto normales, con pequeñas placas de ateroma calcificadas en aorta ascendente. No se observa imágenes parietales espontáneamente hiperdensas ni flap de disección. Orígenes de troncos supraaórticos permeables y de calibre conservado. No se observan defectos de llene sugerentes de trombos en las ramas arteriales pulmonares principales. Tronco de la arteria pulmonar de calibre normal. Cámaras cardiacas de tamaño normal, sin desviación de septo y con relación VD/VI normal. Calcificaciones en arterias coronarias. No se observa linfonodos mediastínicos aumentados de tamaño. Árbol tráqueo-bronquial principal permeable. Pulmones bien insuflados, sin focos de condensación ni nódulos. No se observa derrame pleural. Nódulos tiroideos bilaterales, algunos de ellos con calcificaciones. Hernia hiatal por deslizamiento con ascenso del fondo gástrico, con cambios postquirúrgicos por gastrectomía vertical.

Impresión:
Examen sin evidencias de síndrome aórtico agudo. Hernia hiatal por deslizamiento. Nódulos tiroideos. Ateromatosis cálcica aórtica y coronaria.